Hallazgos:
Examen con artefacto de movimiento respiratorio. Árbol traqueo-bronquial principal permeable. Traqueocele posterolateral derecho, sin signos de complicación. No se observa foco de condensación ni nódulos sospechosos. Atelectasia subsegmentaria en língula y lóbulo medio. No se observa derrame pleural ni pericárdico. Corazón de tamaño normal, con dispositivo denso en el septo interauricular. Grandes vasos mediastínicos de calibre conservado, sin embargo hay asimetría en las ramas pulmonares, con dilatación de la rama derecha. Ateromatosis aórtica, con placas de predominio hipodenso en la aorta descendente. No se observan linfonodos mediastínicos mayores de 10 mm. Esqueleto torácico sin lesiones agresivas. Cambios degenerativos dorsales. Alambres de esternotomía continuos.

Impresión:
Ateromatosis aórtica.